Informe de TC de tórax
Hallazgos: Árbol traqueo-bronquial principal permeable. Pulmones sin imagen de condensación. Persisten los nódulos del segmento medial del lóbulo medio de 3 mm (imagen 187) y del segmento apical del LSD de 3 mm (imágenes 116 y 86) sin cambios. No han aparecido nuevos nódulos pulmonares. Persisten los linfonodos retrocrurales bilaterales, el mayor a derecha de 8 mm en el eje menor (medía 11 mm). No se observa otras adenopatías mediastínicas según criterio de tamaño. Corazón de tamaño normal. Grandes vasos mediastínicos de trayecto y calibre normales. No se observan linfonodos mediastínicos aumentados de tamaño. Esqueleto torácico sin lesiones traumáticas ni infiltrativas evidentes.
Impresión diagnóstica: Control de nódulos pulmonares sin cambios respecto a estudio previo. Leve disminución de tamaño de adenopatía retrocrural derecha.